Descripción de hallazgos: Examen técnicamente adecuado, con buena opacificación de la arteria pulmonar y sus ramas. No se observan defectos de llene endovasculares en el árbol arterial pulmonar compatibles con trombos. Tronco de la arteria pulmonar de 32 mm de diámetro. Relación VD/VI < 1. Ambos valores en rango normal. A nivel de la confluencia de las venas yugular interna y subclavia izquierdas se observa un dudoso defecto de llene endovascular que puede corresponder a un trombo. Catéter venoso central subclavio derecho con su extremo en aurícula derecha. Aorta torácica y troncos arteriales supraaórticos de trayecto y calibre normales. Corazón aumentado de tamaño. Pericardio sin alteraciones. Linfonodos mediastínicos de tamaño normal. Sonda gástrica con su extremo a nivel del fondo gástrico. Árbol traqueo-bronquial principal permeable. Moderado derrame pleural bilateral, con atelectasia de ambos lóbulos inferiores, de similar cuantía que en examen previo. Focos de condensación y áreas de opacidad en vidrio esmerilado en ambos lóbulos superiores, mayores a derecha, no visualizados en examen previo. Lesión esclerótica de 12 mm en el cuerpo vertebral T10, de bordes geográficos, sin destrucción de la cortical ni reacción perióstica, de naturaleza indeterminada.
Impresión diagnóstica: Examen sin evidencias de tromboembolismo pulmonar. Dudosa trombosis a nivel de la confluencia de las venas yugular interna y subclavia izquierdas. De estimarse necesario se sugiere estudio con Doppler venoso. Moderado derrame pleural bilateral, con atelectasia de ambos lóbulos inferiores, de similar cuantía que en examen previo. Focos de condensación y áreas de opacidad en vidrio esmerilado en ambos lóbulos superiores, no visualizados en examen previo. Cardiomegalia. Lesión esclerótica de 12 mm en el cuerpo vertebral T10, de naturaleza indeterminada.